Tomografía computada de tórax
Hallazgos: Vía aérea principal permeable. Bronquiectasias cilíndricas y quísticas en el lóbulo superior derecho, el que además presenta bandas parenquimatosas y signos de disminución de volumen. Engrosamiento difuso de las paredes bronquiales. El nódulo peribroncovascular del lóbulo inferior izquierdo actualmente corresponde a una condensación de límites mal definidos, que se extiende al hilio pulmonar y que determina amputación de la vena pulmonar inferior. El nódulo pulmonar de la língula ha aumentado de tamaño de 9 a 14 mm. Otro nódulo pulmonar sólido de 6 mm en el segmento lateral del lóbulo medio que previamente medía 3 mm. Ha aparecido leve derrame pleural izquierdo. Engrosamiento pleural nodular apical izquierdo de 12 x 28 mm, que previamente medía 7 x 14 mm. Grandes vasos mediastínicos permeables y de calibre conservado, con placas de ateroma parcialmente calcificadas parietales aórticas. Reservorio subcutáneo pectoral derecho con catéter con extremo distal en aurícula derecha. Corazón de tamaño normal. No se observa derrame pericárdico. Linfonodos mediastínicos paratraqueales inferiores derechos, subcarinales e hiliares bilaterales aumentados de tamaño hasta 16 mm, algunos parcialmente calcificados. Los linfonodos de la región subaórtica aumentados de tamaño y actualmente constituyen un conglomerado de centro hipodenso de 30 x 17 mm. Tiroides aumentada de tamaño, con nódulos calcificados. Esqueleto torácico sin lesiones destructivas.
Impresión diagnóstica: Aumento de tamaño de nódulos pulmonares y de adenopatías mediastínicas e hiliares bilaterales. Engrosamiento pleural apical izquierdo de aspecto neoplásico, de mayor tamaño. Aparición de leve derrame pleural izquierdo. Ateromatosis aórtica. Bocio nodular.